Tomografía computada de tórax
Descripción de hallazgos: Artefacto de movimiento respiratorio, que degrada la calidad del estudio. Vía aérea principal permeable. Atelectasia parcial de los lóbulos inferiores. No se observa nódulos sospechosos ni imágenes cavitadas pulmonares en este estudio. Derrame pleural bilateral leve. No se obtiene representación de las venas subclavia, yugular interna distal ni braquiocefálica izquierdas. Tronco arteria pulmonar de 30 mm. Corazón de tamaño conservado. Calcificaciones coronarias. Extensas calcificaciones en la válvula mitral e imagen de pseudoaneurisma en el tracto de salida del VI, descritos en examen previo. Calcificación en el lumen del VD. Persiste imagen cálcica pericárdica derecha de 26 mm. Linfonodos mediastínicos de tamaño normal. Catéter central derecho con extremo distal en aurícula derecha. Extremo de catéter en vena cava inferior. Aumento de densidad del tejido adiposo subcutáneo de la pared torácica compatible con edema. Extensas calcificaciones en las partes blandas adyacentes de las articulaciones acromioclavicular y glenohumeral derechas. Esqueleto torácico sin lesiones infiltrativas. Pequeña calcificación en los tejidos blandos retroesternales izquierdos, inespecífica.
Impresión: Derrame pleural bilateral leve y atelectasias bibasales. Signos de valvulopatía mitral y p seudoaneurisma del tracto de salida del VI. Calcificación paracardíaca derecha sin cambios. Signos de trombosis venosa crónica yugular distal, subclavia y braquiocefálica izquierdas. Ateromatosis coronaria.